Hallazgos:
Tráquea y bronquios principales permeables. Se identificada un divertículo traqueal en ubicación posterolateral derecho. Enfisema centrolobulillar leve. Banda atelectásica del segmento basal posterior izquierdo. No se identifican otras condensaciones. Nódulo de morfología triangular de 3 mm en el segmento apical del LSD, probablemente linfonodo intraparenquimatoso. Nódulo de aspecto sólido menor a 3 mm en el segmento apical del LSD (imagen 67). En el LSI se observan dos áreas nodulares en vidrio esmerilado, mal delimitadas, con aparente distribución peribronquial, que miden aproximadamente 11 y 17 mm. No hay presencia de engrosamiento ni derrame pleural. Arteria pulmonar aumentada de calibre, mide 32 mm. Los restantes vasos mediastínicos impresionan de calibre conservado. Ateromatosis aórtica y de vasos supraaórticos. Aumento de tamaño de la glándula tiroidea con nódulos bilaterales, el mayor a derecha de hasta 15 mm. Corazón de tamaño normal. No se observa derrame pericárdico. Ateromatosis coronaria. Signos de extensa discopatía degenerativa toraco - lumbar. No se observa fracturas.

Impresión:
Enfisema pulmonar Opacidades focales en vidrio esmerilado del LSI de aspecto indeterminado. Se sugiere control. Ateromatosis aórtica y coronaria.